DESCRIPCIÓN DE HALLAZGOS: Examen limitado por abundante artefacto de movimiento. Árbol traqueo-bronquial principal permeable. Pulmones hipoinsuflados. No se observa foco de condensación ni nódulos sospechosos. Trazas de enfisema centrolobulillar y moderado enfisema paraseptal. No se observa derrame pleural. Corazón de tamaño normal. Superficie pericárdica sin alteraciones. Grandes vasos mediastínicos de calibre conservados. Placas de ateroma calcificadas aórticas y en vasos coronarios. Linfonodos mediastinicos aumentados de tamaños, paratraqueal inferior derecho de 11 mm, preaórtica de 12 mm y paracardiaca de 10 mm, presentes en estudio previo. En el esqueleto torácico no se observan lesiones óseas destructivas. Cambios degenerativos dorsolumbares.
IMPRESIÓN DIAGNÓSTICA: Enfisema paraseptal y centrolobulillar. Adenopatías mediastínicas. Ateromatosis aórtica y coronaria.